Tomografía computada de tórax
Hallazgos: Artefacto por movimiento respiratorio. Aorta torácica permeable y de calibre normal, no se observa flap de disección, hematoma intramural ni cambios inflamatorios periaórticos. Ateromatosis difusa aórtica, de predominio no calcificada, destaca la presencia de una imagen lineal hipodensa en el lumen en la aorta descendente infrarrenal (última imagen de la serie angiográfica). Corazón con aumento de tamaño de la aurícula izquierda. No se observa derrame pericárdico. Ateromatosis coronaria. Orígenes de los troncos supraaórticos, arterias coronarias, tronco celíaco, arteria mesentérica superior y arterias renales permeables. Tronco de la arteria pulmonar permeable y de calibre normal, así como sus ramas principales. Adenopatía de 11 mm paratraqueal inferior derecha. Algunos linfonodos mediastínicos e hiliares derechos calcificados. Aumento difuso de tamaño de la glándula tiroides, con pequeñas imágenes hipodensas en el parénquima. Pequeña hernia hiatal por deslizamiento. Vía aérea principal permeable. No se observa focos de condensación. Bandas atelectásicas bibasales. Sin lesiones óseas de carácter agresivo. Lesiones focales hepáticas hipodensas, la mayor de 9 mm en el segmento VI. Nódulo suprarrenal derecho de 13 mm con densidad espontánea de -3 UH, compatible con adenoma.
Impresión: Sin evidencias de lesión aórtica aguda torácica. Ateromatosis aortocoronaria, con una imagen lineal hipodensa luminal aórtica infrarrenal, que puede corresponder a una placa ulcerada, no es posible descartar lesión aguda hacia distal. Dilatación de la aurícula izquierda. Bocio. Adenopatía paratraqueal inferior derecha. Pequeña hernia hiatal.